Descripción de hallazgos:
Vía aérea principal permeable. No se observa focos de condensación ni nódulos pulmonares mayores de 5 mm. Bandas atelectásicas basales izquierdas. No se observa derrame pleural. Superficie pleural lisa. Grandes vasos mediastínicos permeables y de calibre conservado. Corazón de tamaño normal. No se identifica adenopatías. Esqueleto torácico sin lesiones infiltrativas.

Impresión:
Sin evidencias de diseminación secundaria.